Tomografía computada de tórax

Hallazgos:
Arbol tráqueo bronquial principal permeable. No se observan imágenes de condensación. Pequeño nódulo pulmonar de 3 mm en segmento lateral del lóbulo medio y otro de 2 mm en segmento basal posterior del lóbulo inferior izquierdo. Superficies pleurales y pericardio sin alteraciones. Corazón de tamaño normal. Grandes vasos mediastínicos de calibre y trayecto conservado. No se observan linfonodos mediastínicos aumentados de tamaño. No se observan lesiones óseas destructivas en esqueleto torácico.

Impresión diagnóstica:
Pequeños nódulos pulmonares de aspecto indeterminado.